Informe de TC de tórax
Descripción de hallazgos: Árbol tráqueo-bronquial principal permeable. Grandes vasos mediastínicos de trayecto y calibre normal. Pulmones bien insuflados, sin sombras de condensación Se identifican los siguientes nódulos. Nódulo de 3 mm en segmento anterior del LSI Nódulo peribronquial en segmento superior de la lingula que mide 5 mm. Nódulos de 5 mm en segmento lateral del LII Nódulo de 4 mm en segmento posterior del LII Nódulo de 3 mm en segmento posterior, hacia caudal del LII No se observa derrame pleural. No se observa linfonodos mediastínicos aumentados de tamaño. Corazón de tamaño normal.
Impresión: Nódulos pulmonares de naturaleza indeterminada, sin aumento de tamaño respecto al examen previo.